Tomografía computada de tórax
Antecedentes clínicos: Asma. EPOC. Nódulo pulmonar. Se compara con tomografía del 11 de julio de 1019 que demuestra un nódulo en el lóbulo inferior izquierdo.
Hallazgos: Vía aérea permeable. Bronquiectasias bilaterales cilíndricas y arrosariadas en todos los lóbulos. Persiste la imagen nodular del lóbulo inferior izquierdo de similar tamaño, en este examen mejor definida y que corresponde a una agrupación de nódulos a este nivel y que siguen a las estructuras bronquiales. Han aparecido también otros nódulos más pequeños y de similares características en la periferia del lóbulo inferior derecho, que se relacionan también con la vía aérea. Pequeño foco de relleno alveolar basal derecho. No se observa derrame pleural. Aorta de trayecto y calibre conservado. Arteria pulmonar de calibre normal. Corazón normal. Linfonodos hiliares y mediastínicos sin alteraciones. Esófago de grosor conservado. Cambios degenerativos de columna dorsal y acentuación de la cifosis.
Impresión: Bronquiectasias bilaterales. Nódulos agrupados en la periferia de ambos lóbulos inferiores que impresionan corresponder a contenido mucoso en vía aérea distal dilatada. El nódulo del lóbulo inferior izquierdo corresponde a una agrupación de estos nódulos descritos. Se sugiere descartar una aspergilosis broncopulmonar alérgica.